Informe de TC de tórax
Hallazgos: Árbol tráqueo-bronquial principal permeable. Grandes vasos mediastínicos de trayecto y calibre normal. Pulmones bien insuflados. Opacidades en vidrio esmerilado multiples bilaterales de predominio bibasal algunos de morfología ovalada . No se observa derrame pleural. No se observa linfonodos mediastínicos aumentados de tamaño. Corazón de tamaño normal.
Impresión: Altamente sugerente de neumonia COVID 19 - patrón típico.